Tomografía computada de tórax
Hallazgos: Árbol tráqueo-bronquial principal permeable. Pulmones bien insuflados, sin sombras de condensación Enfisema centroacinar y paraseptal bilateral de predominio superior. En ambos ápices presenta densas bandas asociado a bulas más notorias a izquierda. Dilataciones bronquiectasicas cilíndricas de los segmentos anterior y posterior derecho y anterior izquierdo, que a derecha se presenta densidad focal peribronquial con atenuación en vidrio esmerilado que no se encontraba en examen previo. El nódulo del lóbulo superior derecho observado en el examen previo ha desaparecido. Dos nódulos pulmonares paracisurales derecho de 2 y 4 mm y otro densamente calcificado de 4 mm en el segmento basal anterior derecho. Tres nódulos de 2 mm en el segmento ápicoposterior del lóbulo superior izquierdo. Condensación periférica en banda paravertebral derecha que contacta al diafragma. No se observa derrame pleural. No se observa linfonodos mediastínicos aumentados de tamaño. Corazón de tamaño normal. Calcificaciones valvulares aórticas y de las arterias coronarias. Grandes vasos mediastínicos de trayecto y calibre normal, con calcificaciones parietales aórticas.
Impresión: Desaparición de nodulo lóbulo superior derecho y aparición de densidad focal de distribución peribronquial que asociado a bronquiectasias cilíndricas de lóbulos superiores, pudiesen corresponder a alteraciones de la vía aérea. Enfisema centroacinar y paraseptal. Condensación en banda paravertebral derecha que pudiera corresponder a fenómenos atelectásicos. Se sugiere controlar. Pequeños nódulos pulmonares derechos probablemente benignos Otros nódulos pulmonares izquierdos de naturaleza indeterminada.